Hallazgos:
Vía aérea principal permeable. Atelectasia subsegmentaria basal izquierda. No se observa nódulos pulmonares mayores de 4 mm. Superficies pleurales sin alteraciones. Corazón de tamaño normal. Pericardio sin alteraciones. Grandes vasos mediastínicos e hiliares de trayecto y calibre normal. No se observa linfonodos mediastínicos aumentados de tamaño. Tiroides aumentada de tamaño con nódulos bilaterales y calcificaciones. Esqueleto torácico sin evidencias de lesiones infiltrativas. HALLAZGOS: Examen sin evidencias de diseminación intratorácica de primario conocido. Bocio multinodular.